Descripción de hallazgos: Grandes vasos de configuración y calibre normal. El tronco de la arteria pulmonar mide 2,2 cm. No se observan defectos de llene en el territorio vascular pulmonar que sugieran tromboembolismo. Corazón de tamaño conservado con una relación ventrículo derecho- ventrículo izquierdo menor de 1. Leve engrosamiento de paredes bronquiales en las regiones centrales de ambos pulmones. Leve compromiso enfisematoso centro lobulillar. En el lóbulo superior derecho se observa una pequeña imagen nodular de 6 mm. con una imagen aérea en su interior, que pueden corresponder a cambios inflamatorios peribronquiales localizados a este nivel. Superficies pleurales normales. Glándulas suprarrenales sin alteración. Incidentalmente se observan tres pequeños cálculos renales izquierdos, no mayores de 3 mm.
Impresión diagnóstica: Examen negativo para tromboembolismo pulmonar. Enfisema pulmonar. Litiasis renal izquierda como hallazgo incidental.